Hallazgos:
Examen técnicamente adecuado, con buena opacificación de la arteria pulmonar y sus ramas. No se observa defectos de llene en el árbol de la arteria pulmonar compatibles con trombos. El tronco de la arteria pulmonar mide 29 mm. Corazón aumentado de tamaño. Pericardio sin alteraciones. Placas de ateromas calcificadas en aorta torácica, ramas supraaórticas y arterias coronarias. Linfonodos paratraqueales inferiores bilaterales aumentados de tamaño, miden hasta 11 mm. Tráquea permeable, con secreciones en el lumen. Bronquios principales permeables. Enfisema centrolobulillar difuso y paraseptal, de predominio en lóbulos superiores. Opacidades reticulares asociadas a bronquiectasias y bronquiolectasias por tracción, con extenso panal de abejas bilateral, de predominio basal y periférico. Focos de condensación peribroncovasculares en segmentos anteriores de los lóbulos superiores, hacia la periferia del segmento posterior del lóbulo superior derecho y en los segmentos basales posteriores de los lóbulos inferiores. No se identifica derrame pleural. Hernia hiatal por deslizamiento. Pequeñas hernias diafragmáticas posteriores con contenido adiposo. Fracturas costales bilaterales de aspecto antiguo y fractura del 4to arco costal anterior derecho con reacción perióstica.

Impresión:
Examen sin evidencias de tromboembolismo pulmonar. Focos de condensación bilaterales, compatibles con neumonia multifocal. Enfermedad pulmonar difusa con fibrosis con patrón UIP, asociada a enfisema pulmonar. Cardiomegalia. Arteriosclerosis aortocoronaria y de troncos supraaórticos.